Informe de TC de tórax

Hallazgos:
Vía aérea central permeable. Tenue engrosamiento bronquial de predominio central. Pulmones poco insuflados. Focos aislados de vidrio esmerilado en lóbulo superior derecho y más confluentes en lóbulo medio de predominio peribroncovascular. Atelectasias parciales de los segmentos basales bilateral mayor a izquierda. Engrosamiento septal liso periférico de predominio en ambos lóbulos inferiores. Retículo periférico y escasas bronquieclectasias por tracción en lóbulo superior izquierdo. Derrame pleural bilateral de moderada cuantía, sin signos de loculación. No identifico neumotórax. Cardiomegalia a expensas de cavidades derechas. No observo derrame pericárdico. Ateromatosis cálcica de arterias coronarias. Grandes vasos mediastínicos permeables. Leve dilatación del tronco de la arteria pulmonar de 31 mm. Cáteter venoso central derecho de inserción periférica con extremo en confluencia de vena braquicefálica y vena innominada. No se identifican adenopatías mediastínicas, hiliares ni axilares. Varices periesofágicas. No identifico colecciones mediastínicas. No observo neumomediastino. Secuelas de fractura de clavícula derecha. Espondilosis dorsal. Tenue edema de partes blandas de la pared torácica.

Impresión:
Signos de edema pulmonar. Focos de vidrio esmerilado en lóbulo superior derecho y lóbulo medio, inespecíficos podrían ser de origen inflamatorio-infeccioso o estar en contexto de congestión. Derrame pleural bilateral de moderada cuantía. Cardiomegalia a expensas de cavidades derechas. Ateromatosis coronaria. Leve dilatación del tronco de la arteria pulmonar. Varices periesofágicas.